Informe de TC de tórax

Hallazgos:
Árbol tráqueo-bronquial principal permeable. Grandes vasos mediastínicos de trayecto y calibre normal. Pulmones bien insuflados, sin sombras de condensación. Enfisema centrolobulillar bilateral de grado leve. Nódulo pulmonar de 5 mm adosado a la cisura mayor derecha, que impresiona corresponder a linfonodo. Se observan dos nódulos pulmonares de 2 mm en los segmentos superior del lóbulo inferior derecho y apicoposterior del lóbulo superior izquierdo. No se observa derrame pleural. No se observa linfonodos mediastínicos aumentados de tamaño. Corazón de tamaño normal. Ateromatosis cálcica de la aorta.

Impresión diagnóstica:
Enfisema pulmonar leve. Pequeños nódulos pulmonares de naturaleza indeterminada. Ateromatosis aortica.